TC de tórax
Hallazgos: Árbol traqueo-bronquial principal permeable. Tubo traqueal en posición baja a 18 mm de la carina. Han disminuido las opacidades en vidrio esmerilado bilaterales, persistiendo algunas en el lóbulo superior derecho y en lóbulo medio. Atelectasias bibasales. Moderado neumomediastino y enfisema de partes blandas en la región cervical inferior derecha. Moderado derrame pleural bilateral, de mayor cuantía que en estudio previo. Corazón de tamaño normal. Calcificación de arterias coronarias. Grandes vasos mediastínicos de trayecto y calibre normal. Ateromatosis calcificada de la aorta. No se observa linfonodos mediastínicos aumentados de tamaño. Linfonodos mediastínicos e hiliares derechos calcificados. Catéter venoso yugular izquierdo en posición anómala, fuera de trayecto venoso, con extremo distal adyacente al arco aórtico. Lesión osteolíticas expansivas que comprometen el arco posterior de la séptima costilla derecha y el anterior de la sexta y séptima costilla izquierda. Esófago distendido con contenido hidroaéreo, circundado por neumomediastinico. No se observa solución de continuidad por este método de estudio. Se ha retirado sonda enteral. Edema de partes blandas de la pared torácica.
Impresión: Moderado neumomediastino y enfisema de partes blandas en la región cervical inferior derecha, no visible en estudio previo. Han disminuido los focos en vidrio esmerilado, actualmente visibles en lóbulo superior derecho y lóbulo medio. Moderado derrame pleural bilateral, de mayor cuantía que en estudio previo. Catéter venoso yugular izquierdo en posición anómala. Lesiones costales sugerentes de implantes secundarios. Edema de partes blandas de la pared torácica.